Informe de TC de tórax

Hallazgos:
Árbol traqueo-bronquial principal permeable. Han aparecido numerosos nódulos pulmonares bilaterales de distribución aleatoria, que miden entre 2 y 6 mm. A modo de ejemplo, los de mayor tamaño se ubican en los segmentos basal posterior del lóbulo inferior izquierdo (imagen 220) y en segmento basal posterior y medial del lóbulo inferior derecho (imagen 196 y 178). Aumento de tamaño del nódulo del segmento apical de lóbulo superior derecho (imagen 66). No se observan imágenes de condensación. No se identifica derrame pleural. Pericardio sin alteraciones. Corazón de tamaño normal. Grandes vasos mediastínicos de trayecto y calibre normal. No se observan linfonodos mediastínicos ni axilares aumentados de tamaño. Pequeñas lesiones en cuerpos vertebrales, con el aspecto de hemangiomas, sin cambios.

Impresión:
Han aparecido numerosos nódulos pulmonares bilaterales de distribución al azar, compatible con implantes secundarios.